INFORME DE TC DE TÓRAX

HALLAZGOS:
Aorta y arteria pulmonar permeables, de calibre normal. No se observan defectos de llenado sugerentes de tromboembolismo pulmonar. No se observan adenopatías mediastínicas. Corazón de tamaño normal. Traquea y bronquios principales permeables. Pulmones bien insuflados. No se observan focos de condensación ni masas pulmonares. No se observa derrame pleural. Artrodesis con barras y tornillos transpediculares de T6 a T11 y canastillo intersomático entre T8-T9. Se observa lesiones osteolíticas en esternon, la mayor de 3cm. Heterogeneidad de la densidad medular, especialmente del aspecto posterior del cuarto arco izquierdo.

IMPRESIÓN DIAGNÓSTICA:
Lesiones oseas, que podrian estar en contexto de patologia de base. Artrodesis de columna toraxica.